Informe de TC de tórax
Hallazgos: Tráquea y árbol bronquial principal permeables. Bandas atelectásicas bilaterales, con más significativas en lóbulo inferior derecho y lóbulo medio y língula, estas últimas asociadas a leve dilatación bronquial. La banda parenquimatosa del lóbulo inferior derecho se asocia dos nódulos parcialmente calcificados, de aspecto cicatricial. No se observan focos de condensación. Nódulos pulmonares sólidos, uno subpleural en el segmento superior del lóbulo inferior izquierdo de 5mm (imagen 149) y otro pericisural de 3 mm (imagen 97) en el segmento superior del lóbulo inferior izquierdo, benignos, dado su evolución sin cambios respecto estudio del 2012. No se observa derrame pleural ni pericárdico. Corazón de tamaño normal. Grandes vasos mediastínicos de calibre y trayecto conservados. El tronco de la arteria pulmonar mide 24 mm. No se observan linfonodos mediastínicos de tamaño aumentado. Pequeño linfonodo pericardiofrénico derecho de 5mm, inespecífico. Nódulos tiroideos bilaterales, con aumento de tamaño del lóbulo derecho. Secuelas de fractura en el noveno y décimo arcos costales derechos.
Impresión diagnóstica: Blandas atelectásicas asociadas a leve dilatación bronquial subsegmentarias bilaterales, de aspecto cicatricial. Bocio multinodular.